Hallazgos:
Tráquea y bronquios principales permeables. Nódulos de forma irregular bilaterales que no han variado respecto a tomografía previa. No observo nuevos nódulos pulmonares. La superficie pleural, y el pericardio sin alteraciones. En el mediastino no observo adenopatías. Corazón y grandes vasos de calibre y trayecto norma. En la estructura ósea del tórax no observo lesiones destructivas. Vía venosa subclavia izquierda con reservorio y extremo distal en la vena cava superior.

Impresión:
Nódulos pulmonares, que permanecen estables.